Informe de TC de tórax

Hallazgos:
Árbol traqueo-bronquial principal permeable. Atelectasia cicatricial y bronquiectasias en el lóbulo inferior izquierdo Pulmones sin imágenes de condensación. Bandas atelectásicas língula y lóbulo medio. No han aparecido nuevos nódulos mayores de 5 mm. Leve derrame pleural bilateral, mayor a derecha, no presente en estudio previo. Pericardio sin alteraciones. Corazón de tamaño normal. Arteria subclavia derecha aberrante, nace a nivel del arco aórtico distal y pasa por detrás del esófago. Arteria carótida común y arteria vertebral derecha nacen de un tronco conjunto. Arteria vertebral izquierda nace directamente del arco aórtico. No se observan linfonodos mediastínicos mayores de 10 mm. Esófago distendido moderadamente y con líquido en su interior. Espondilosis dorsal multisegmentaria. Esqueleto torácico sin lesiones traumáticas ni infiltrativas. Bocio multinodular. Catéter de quimioterapia en hemitórax derecho, con extremo distal en vena cava superior.

Impresión:
Atelectasia cicatricial y bronquiectasias en el LII. Derrame pleural bilateral.